TC DE TÓRAX

HALLAZGOS:
Examen técnicamente adecuado, con buena opacificación de la arteria pulmonar y sus ramas. No se observan defectos de lleno en el árbol arterial pulmonar compatibles con trombos. Tronco de arteria pulmonar de 26 mm de diámetro. Cámaras cardíacas de tamaño conservado, con relación VD/VI menor a 1. Ateromatosis coronaria. Grandes vasos mediastínicos sin alteraciones. Ateromatosis del arco aórtico y de los vasos supraaórticos. Árbol traqueo-bronquial principal permeable. Con secreciones mucosas del bronquio principal derecho. Atelectasias de ambos lóbulos inferiores, persistiendo ventilados parte de sus segmentos superiores. Opacidades en vidrio esmerilado difuso localizado en el aspecto posterior de ambos lóbulos superiores, de predominio periférico, con engrosamiento septal liso. No se identifican nódulos sospechosos de malignidad. Superficies pleurales y pericardio sin alteraciones. Adenopatía paratraqueal alta derecha de 11 mm y subcarinal de 13 mm en sus ejes menores. Esqueleto torácico sin lesiones traumáticas ni destructivas.

IMPRESIÓN DIAGNÓSTICA:
Examen sin evidencias de tromboembolismo pulmonar. Hallazgos inespecíficos para neumonía COVID 19. Atelectasias de ambos lóbulos inferiores. Ateromatosis aortocoronaria. Adenopatías mediastínicas, indeterminadas